Descripción de hallazgos: Árbol tráqueo bronquial principal permeable, con algunas secreciones endoluminales a nivel de la tráquea. No se observan imágenes de condensación. Bandas atelectásicas subsegmentarias basales a derecha. Superficies pleurales y pericardio sin alteraciones. Corazón de tamaño normal. No se observan nódulos mayores de 4 mm. Hernia diafragmática posterior derecha, sin mayores cambios con respecto a estudios previos. Grandes vasos mediastínicos de trayecto conservado. Dilatación de la aorta ascendente que mide hasta 42 mm. Placas calcificadas parietales a nivel del arco aórtico y en porción descendente. Prominencia de la vena ácigos y hemi-ácigos y severa estenosis de la vena cava inferior, sin cambios significativos con respecto a estudio previo. Nódulo tiroídeo izquierdo de aproximadamente 23 mm. Fractura del arco anterior de la quinta costilla derecha, sin desplazamiento de los segmentos próximos y discreto aumento de volumen de las partes blandas adyacentes al foco de fractura.
Impresión: Fractura costal derecha no desplazada, de aspecto reciente. Resto del examen sin cambios que consignar.